INFORME DE TC DE TÓRAX
HALLAZGOS: Árbol tráqueo-bronquial principal permeable. Pulmones sin imágenes de condensación. Nódulo triangular de 6 mm en segmento lateral del lóbulo medio, y en segmento lingular inferior dos nódulos de 4 y 5 mm, además de algunos nódulos calcificados. No se observa derrame pleural. No se observa linfonodos mediastínicos aumentados de tamaño. Grandes vasos mediastínicos de trayecto y calibre normal. El tronco de la arteria pulmonar mide 24 mm. Gruesas placas ateromatosas aórticas en el arco y segmento descendente, de superficie irregular y con ulceras. Corazón de tamaño normal. Mínimo derrame pericárdico.
IMPRESIÓN: Nódulos pulmonares de naturaleza indeterminada. Mínimo derrame pericárdico. Ateromatosis aórtica, con placas de riesgo.